TC de tórax
Descripción de hallazgos: Vía aérea principal permeable. Opacidades de vidrio esmerilado periféricos bilaterales, algunos de morfología redondeada, que comprometen todos los lóbulos pulmonares, asociados a focos de condensación en los lóbulos inferiores. No se observa derrame pleural ni neumotórax. Mínima dilatación de la aorta ascendente. Resto de los grandes vasos mediastínicos de calibre normal. Corazón de tamaño normal. No se observa derrame pericárdico. No se identifican adenopatías. Esqueleto torácico sin lesiones traumáticas ni destructivas. Hígado con disminución difusa de su densidad. Vesícula no visualizada. Calcificaciones periarticulares del hombro izquierdo.
Impresión: Neumonía multifocal, con patrón altamente sugerente de COVID-19. Esteatosis hepática.